Tomografía computada de tórax
Descripción de hallazgos: Examen con artefacto de movimiento, que limita parcialmente su evaluación. Vía aérea central principal permeable, con contenido hipodenso en bronquio fuente derecho que puede corresponder a secreción mucosa. Persiste el compromiso pulmonar intersticial determinado por opacidades reticulares de predominio periférico bilateral y opacidad en vidrio esmerilado, asociado a bronquiolectasias y bronquiectasias por tracción en los segmentos basales del lóbulo inferior derecho, que han aumentado levemente respecto al estudio previo. En este control se ha agregado discreto mayor compromiso del lóbulo inferior izquierdo. No se observa panalización. Pequeños focos de relleno alveolar segmentos posteriores de ambos lóbulos inferiores, con mayor compromiso a derecha. Se asocia leve derrame pleural derecho y laminar izquierdo. Numerosos pequeñas nódulos calcificados subpleurales en el aspecto posterior de ambos lóbulos superiores y en los segmentos superiores de ambos lóbulos inferiores y en relación a las cisuras. Enfisema paraseptal y centrolobulillar bilateral leve, de predominio en lóbulos superiores, con bulla de 40mm apical derecha. Pericardio sin derrame. Corazón aumentado de tamaño, calcificaciones en el plano valvular mitral y aórtico. Calcificaciones en vasos coronarios. Stent en CD. Grandes vasos mediastínicos de calibre conservado. Placas parietales calcificadas aórticas y en troncos vasculares supraaórticos. Corazón aumentado de tamaño. Linfonodos mediastinicos menores de 10mm. Linfonodos hiliares derechos calcificados. No se observan lesiones infiltrativas en esqueleto torácico. Cambios degenerativos de la columna dorsal. Sonda cursando por esófago, con extremo distal infradiafragmático. Colelitiasis.
Impresión: Focos de relleno alveolar en bases pulmonares, mayor a derecha que impresionan de origen inflamatorio-infeccioso sobreagregado. Signos de enfermedad pulmonar difusa con elementos de fibrosis con patrón no UIP, con mínima progresión al comparar con estudio previo. Dado antecedentes de exposición al sílice, considerar controlar una vez resuelto el cuadro agudo. Leve derrame pleural derecho y laminar izquierdo Enfisema pulmonar. Ateromatosis aortocoronaria y de vasos supraaórticos Colelitiasis.